TC DE TÓRAX
HALLAZGOS: Tráquea y bronquios principales permeables. Traqueaocele posterolateral derecho. Pulmones adecuadamente insuflados. No se observa focos de condensación. Enfisema centrolobulillar escaso. Persiste nódulo en vidrio esmerilado de 6 mm en el lóbulo medio (imagen 118), el cual no presenta cambios de forma, tamaño, densidad o desarrollo de algún componente sólido. No se encuentra otros nódulos pulmonares. Pleuras y pericardio impresionan normales. Corazón de tamaño normal. Grandes vasos mediastínicos de calibre y trayecto conservado. Linfonodo hiliar derecho de similar tamaño (10 mm) en relación a tomografía computada previa. Linfonodos mediastínicos y resto de hiliares menores de 10 mm en su eje menor. No se observa adenopatías axilares, Esqueleto torácico sin lesiones infiltrativas ni traumáticas evidentes. Reservorio subcutáneo en región pectoral izquierda con catéter con extremo distal en aurícula derecha.
IMPRESIÓN DIAGNÓSTICA: Nódulo en vidrio esmerilado del lóbulo medio sin cambios respecto a la tomografía computada previa. Mínimo enfisema pulmonar. Linfonodo hiliar derecho, sin cambios.